TOMOGRAFÍA COMPUTADA DE TÓRAX

DESCRIPCIÓN DE HALLAZGOS:
Arbol traqueobronquial principal permeable. Parénquima pulmonar sin foco de condensación ni nódulos pulmonares mayores a 3 mm. Se observa una imagen quística, de paredes finas, que mide 26 mm ubicada en el segmento superior del lóbulo inferior derecho. Nódulos pulmonares bilaterales sin cambios al comparar con examen anterior. Leve derrame pleural derecho asociado a atelectasia pasiva. Derrame pleural laminar izquierdo. Grandes vasos de trayecto normal. La aorta ascendente mide 33 mm y la descendente 31 mm, con calcificaciones parietales a nivel del arco aórtico. El tronco de la arteria pulmonar impresiona levemente aumentado de calibre, mide 32 mm. Corazón aumentado de tamaño. Leve cantidad de líquido pericárdico. Se observan linfonodos paratraqueales superiores, inferiores, paraaórticos y prevasculares menores a 10 mm.

IMPRESIÓN DIAGNÓSTICA:
Derrame pleural derecho asociado a atelectasias a derecha. Derrame pleural laminar izquierdo. Nódulos pulmonares de aspecto indeterminado, sin cambios.